HALLAZGOS:
Tráquea y bronquios principales permeables y de calibre normal. Leve derrame pleural bilateral. Bandas lineales de aspecto atelectásico basal bilateral. No se observa nódulos ni masas pulmonares. Grandes vasos de configuración y calibre normal. Ateromatosis aórtica. Corazón de tamaño normal. No se observan linfonodos hiliares o mediastínicos aumentados de tamaño. Glándulas suprarrenales normales. Esplenomegalia.

IMPRESIÓN:
Leve derrame pleural bilateral asociado a bandas atelectásicas bibasales. Ateromatosis aórtica. Esplenomegalia.